TC de tórax
Hallazgos: Adecuado contraste de la arteria pulmonar y sus ramas, no se identifican defectos de llenado que sugieran trombos. Tronco arterial pulmonar de calibre normal. Corazón de tamaño normal. Leve derrame pericárdico. Calcificaciones en arterias coronarias y cambios de cirugía de revascularización miocárdica. Aorta torácica de calibre normal, con algunas placas de ateroma parcialmente calcificadas parietales, así como en el origen de los troncos supraaórticos. Leve aumento difuso de tamaño de la glándula tiroides. No se observan linfonodos mediastínicos aumentados de tamaño. linfonodos hiliares derechas calcificadas. No se observa derrame pleural ni neumotórax. Vía aérea principal permeable. Engrosamiento difuso de las paredes bronquiales, con leve irregularidad hacia los lóbulos superiores. Bandas atelectásicas en língula y lóbulo medio. No se observa focos de condensación ni nódulos de carácter sospechoso. Esternotomía media, con alambres bien alineados, la distancia máxima entre los segmentos óseos esternales es de 3 mm medido a nivel del cuerpo proximal.
Impresión diagnóstica: Sin evidencias de tromboembolismo pulmonar. Leve derrame pericárdico. Ateromatosis aortocoronaria. Bocio leve.